Informe de TC de tórax
Hallazgos: Vía aérea principal permeable. Han aparecido focos de condensación y vidrio esmerilado multifocales de predominio derecho en los lóbulos superiores y lóbulo medio. No se observan lesiones nodulares ni signos de cavitación. Atelectasias bibasales. Derrame pleural bilateral marginal. Aorta torácica trayecto y calibre conservado. Aumento de calibre del tronco de la arteria pulmonar, mide 34 mm. Calcificaciones aórticas y en arterias coronarias. Corazón levemente aumentado de tamaño. No se observa derrame pericárdico. Linfonodos mediastínicos de tamaño normal. Esófago levemente distendido, con gas en su interior, sin engrosamientos parietales definidos. Esqueleto torácico sin lesiones infiltrativas.
Impresión: Focos de condensación y vidrio esmerilado multifocales de predominio derecho de aspecto inflamatorio - infeccioso. Atelectasias bibasales. Derrame pleural marginal bilateral. Ateromatosis coronaria.